Tomografía computada de tórax
Hallazgos: Árbol tráqueo-bronquial principal permeable. Pulmones hiponsuflados, sin imágenes de condensación. Importante panalización con gradiente cefalocaudal y de predominio periférico, con compromiso global, asociados a bronquiectasias por tracción y áreas de atenuación en vidrio esmerilado de predominio a derecha. No se observa derrame pleural. Linfonodo pretraqueal de 10 mm, en región subaórtica de 14 mm, en ventana aortopulmonar de 10 mm. Grandes vasos mediastínicos de trayecto y calibre normal. El tronco de la arteria pulmonar mide 32 mm, la aorta ascendente mide 33 mm y la descendente mide 30 mm, con placas ateromatosas cálcicas principalmente a nivel del cayado. Corazón de tamaño normal. No se observa derrame pericárdico.
Impresión diagnóstica: Enfermedad pulmonar difusa con patrón tipo UIP. Adenopatías mediastínicas de aspecto inespecífico. Ateromatosis aórtica.